HALLAZGOS:
Árbol tráqueo bronquial principal permeable. Pulmones sin imágenes de condensación ni nódulos sospechosos. Atelectasia segmentaria basal posterior derecha, con contenido hipodenso en bronquios subsegmentarios. No se observa derrame pleural ni neumotórax. Corazón de tamaño normal. No se identifica derrame pericárdico. Grandes vasos mediastínicos de calibre y trayecto conservados. Dilatación de arterias bronquiales de hasta 4 mm, sin cambios. Adenopatías paracardíacas derechas de hasta 10 mm, sin cambios. No se observa lesiones óseas destructivas. Nódulo calcificado mamario derecho de 10 mm,. Reservorio quimioterapia con catéter venoso subclavio derecho, con extremo distal en vena cava superior.

IMPRESIÓN DIAGNÓSTICA:
Adenopatías paracardíacas derechas, sin cambios. Dilatación de arterias bronquiales, sin cambios. Atelectasia basal derecha.